Tomografía computada de tórax

Hallazgos:
Arteria pulmonar a nivel de la bifurcación de calibre normal. No se observan defectos de llene sugerentes de trombos en la arteria pulmonar ni sus ranas,. Cámaras cardiacas de tamaño normal, sin desviación de septo y con relación VD/VI menor a 1. Aorta toráxico de trayecto y calibre normal, sin imágenes sugerentes de trombos murales ni disección Grandes vasos mediastínicos de trayecto y calibre normal. Árbol tráqueo-bronquial principal permeable. Pulmones bien insuflados, sin imágenes de condensación ni nódulos. En especial no se observan imágenes de vidrio esmerilado que sugieran hemorragia alveolar. No se observa derrame pleural. No se observa linfonodos mediastínicos aumentados de tamaño.

Impresión:
Examen sin hallazgos de significado patológico..